TOMOGRAFÍA COMPUTADA DE TÓRAX
HALLAZGOS: Las imágenes nodulares del lóbulo superior derecho han disminuido de tamaño. También ha disminuido de tamaño un foco de condensación lobulillar con pequeña excavación central en el lóbulo medio. Derrame pleural bilateral de moderada cuantía. Ha experimentado un moderado aumento en el lado derecho y a izquierda permanece estable . Condensación en ambos segmentos basales posteriores y laterales de los lóbulos inferiores, posiblemente por atelectasia pasiva secundario a derrame pleural.